Hallazgos: Árbol traqueo-bronquial principal permeable. Pulmones sin imágenes de condensación ni nódulos sospechosos. Moderado enfisema centrolobulillar de predominio en lóbulos superiores. Superficies pleurales y pericárdio sin alteraciones. Corazón de tamaño normal. Calcificaciones coronarias. Grandes vasos mediastínicos de tamaño y calibre conservados. Ateromatosis aortica. No observo adenopatías mediastínicas. Esqueleto torácico sin lesiones infiltrativas ni traumáticas evidentes.
Impresión diagnóstica: Sin evidencia de diseminación torácica de su enfermedad de base. Enfisema pulmonar. Ateromatosis aortocoronaria.